Tomografía computada de tórax

Hallazgos:
Examen técnicamente adecuado, con buena opacificación de la arteria pulmonar y sus ramas. No se observan defectos de llene en el árbol arterial pulmonar compatibles con trombos. Tronco de la arteria pulmonar de 30 mm de diámetro. Cámaras cardiacas aumentadas de tamaño, con relación VD/VI < 1. Grandes vasos mediastínicos de trayecto conservado. Se aprecia dilatación estasica de la aorta ascendente de 37 mm y calcificaciones parietales del arco aortico. No se observan linfonodos mediastínicos aumentados de tamaño. Superficies pleurales y pericardio sin alteraciones. Árbol traqueo-bronquial principal permeable. Pulmones adecuadamente insuflados, sin imágenes de condensación ni nódulos mayores a 3 mm. Finas bandas atelectasicas subsegmentarias bibasales. Escaso enfisema centrolobulillar. Esqueleto torácico sin lesiones.

Impresión diagnóstica:
Examen sin evidencias de tromboembolismo pulmonar. Dilatación del tronco de la arteria pulmonar, lo que puede estar en el contexto de hipertensión pulmonar. Cardiomegalia. Dilatación estasica de la aorta ascendente asociada a ateromatosis parietal calcica. Bandas atelectasicas subsegmentarias bibasales. Escaso enfisema centrolobulillar.